Hallazgos: Árbol traqueo-bronquial principal permeable. Pulmones adecuadamente insuflados, sin imágenes de condensación. Nódulo en vidrio esmerilado de 4 mm en el segmento apical del LSI. Nódulo benigno basal izquierdo. En el ápice pulmonar derecho se observa imagen sugerente de cicatriz parenquimatosa, la que retrae grasa extrapleural hacia el parénquima pulmonar. El parénquima pulmonar adyacente no presenta alteraciones. Pequeñas bandas atelectasicas subsegmentarias lingular y basales izquierdas. Superficies pleurales y pericardio sin alteraciones. Corazón de tamaño normal. Grandes vasos mediastínicos de trayecto y calibre normales. No se observan linfonodos mediastínicos aumentados de tamaño. Esqueleto torácico sin lesiones.
Impresión: Pequeño nódulo en vidrio esmerilado del LSI, de naturaleza indeterminada. Cambios cicatriciales apical derecho.